Hallazgos: Tráquea y bronquios permeables, de calibre conservado. Moderado derrame pleural bilateral mayor a derecha. Atelectasia pasiva de los lóbulos inferiores asociado al derrame. No se observan nódulos pulmonares. En el territorio vascular pulmonar no se observan defectos de llene que sugieran tromboembolismo. Aorta torácica de trayecto y calibre conservado. Cambios post cirugía de revascularización miocárdica. Prótesis valvular mitral. Leve cantidad de líquido en mediastino, sin evidencias de colecciones definidas con uso de contraste endovenoso. No se observa gas. Suturas metálica esternales continuas. No se observan signos de dehiscencia de suturas.
Impresión: Examen sin hallazgos sugerentes de tromboembolismo pulmonar. Moderado derrame pleural bilateral mayor a derecha. Atelectasia pasiva de los lóbulos inferiores. Cambios post quirúrgicos en el mediastino.